TOMOGRAFÍA COMPUTADA DE TÓRAX
DESCRIPCIÓN DE HALLAZGOS: Árbol tráqueo bronquial principal permeable. Tubo traqueal bien situado a 30 mm de la carina. Sobredistensión del cuff del tubo traqueal. Derrame pleural bilateral de moderada cuantía asociado a atelectasia - condensación de los segmentos basales de los lóbulos inferiores. Opacidades en vidrio esmerilado bilaterales peribroncovasculares y algunas periféricas en lóbulos superiores y lóbulo medio. Escaso engrosamiento septal en lóbulos superiores. Enfisema paraseptal y centrolobulillar escaso en lóbulos superiores. Corazón de tamaño conservado. Derrame pericárdico leve. Calcificaciones en arterias coronarias. Grandes vasos mediastínicos de calibre y trayecto conservado. Tronco de la arteria pulmonar mide 29 mm. No se observa linfonodos mediastínicos mayores a 10 mm. Leve edema del tejido subcutáneo torácico. No se observan lesiones destructivas en el esqueleto torácico. Catéter venoso subclavio derecho con extremo distal en vena braquiocefálica izquierda y catéter venoso yugular izquierdo con extremo distal en vena cava superior. Sonda enteral con extremo distal en estómago. Signos de daño hepático crónico e hipertensión portal, con moderada ascitis.
IMPRESIÓN: Derrame pleural bilateral asociado a atelectasias - condensación de lóbulos inferiores. Opacidades en vidrio esmerilado difusas que pueden estar en contexto inflamatorio - infeccioso. Enfisema pulmonar leve. Ateromatosis coronaria. Signos de daño hepático crónico e hipertensión portal.